TC de tórax
Descripción de hallazgos: Examen técnicamente adecuado, con buena opacificación de la arteria pulmonar y sus ramas. No se observan defectos de llene en el árbol arterial pulmonar compatibles con trombos. El tronco de la arteria pulmonar mide 26 mm. Cámaras cardíacas de tamaño conservado, con relación VD/VI < 1. Pericardio sin alteraciones. Grandes vasos mediastínicos sin alteraciones. Leve neumomediastino y enfisema de las partes blandas de la pared torácica y de la región cervical. Linfonodos mediastínicos de tamaño conservado. Leve derrame pleural bilateral, de leve mayor magnitud a izquierda. Atelectasias subsegmentarias bibasales. Árbol traqueobronquial principal permeable. No se observan focos de condensación ni nódulos mayores de 5 mm. Signos de esófago yeyuno anastomosis. Dos tubos de drenaje en mediastino posterior, para esofágicos. Sonda enteral avanzada hacia yeyuno. Neumoperitoneo y leve cantidad de líquido peritoneal. Esqueleto torácico sin evidencia de lesión traumática ni infiltrativa.
Impresión: Examen sin evidencia de tromboembolismo pulmonar. Derrame pleural bilateral, de leve mayor magnitud a izquierda, asociado a atelectasias subsegmentarias bibasales. Leve neumomediastino, neumoperitoneo y enfisema de las partes blandas de la pared torácica y cervical, probablemente dentro de contexto post quirúrgico reciente.